TC de tórax

Descripción de hallazgos:
No se observan defectos de llene sugerentes de trombos. Arteria pulmonar a nivel de la bifurcación de calibre normal. Cámaras cardiacas de tamaño normal, sin desviación de septo y con relación VD/VI menor a 1. Árbol tráqueo-bronquial principal permeable. Grandes vasos mediastínicos de trayecto y calibre normal. Pulmones bien insuflados, sin imágenes de condensación ni nódulos. No se observa derrame pleural. Linfonodos hiliares y mediastínicos aumentados de tamaño, de hasta 13 mm. Linfonodos abdominales aumentados de tmaño- Bazo aumentado de tamaño. Bocio.

Impresión diagnóstica:
Examen negativo para tromboembolismo pulmonar. Adenopatías mediastínicas yabdominales. Esplenomegalia.